Hallazgos: Árbol traqueo-bronquial principal permeable. Se ha retirado tubo endotraqueal. Se han resuelto casi completamente las condensaciones - atelectasias en ambos lóbulos superiores e inferiores, persisten pequeños focos de relleno subpleural en el segmento basal posterior del lóbulo inferior derecho. No se identifican nódulos sospechosos. Superficies pleurales y pericardio sin alteraciones. Aorta torácica y arteria pulmonar de calibre conservado. Disminución de calibre de la vena yugular interna izquierda y trombo marginal que se extiende al tronco venoso braquiocefálico izquierdo. Corazón de tamaño normal. No se observa adenopatías mediastínicas. Tiroides aumentada de volumen. Esqueleto torácico sin lesiones traumáticas ni destructivas.
Impresión: Resolución casi completa de las condensaciones-atelectasias bilaterales. Trombo en la vena yugular interna y tronco venoso braquiocefálico izquierdo.